Informe de TC de tórax

Hallazgos:
Árbol tráqueo-bronquial principal permeable. Escasas secreciones en bronquios fuentes. Leve engrosamiento de las paredes bronquiales en lóbulos inferiores, sin cambios. No se observan focos de condensación. Atelectasias subsegmentarias en lóbulo medio, língula y lóbulos inferiores. Banda densa de aspecto cicatricial en lóbulo inferior derecho. Nódulos pulmonares derechos menores de 4 mm, que no han variado en número ni tamaño respecto a examen previo. Nódulo poligonal paracisural derecho de 7 mm, posiblemente linfonodo. No se observa derrame pleural. Grandes vasos mediastínicos de trayecto y calibre normales. Tronco de arteria pulmonar de 23 mm. Aorta ascendente de 33 mm. Aorta descendente de 27 mm. Ateromatosis aórtica. Corazón de tamaño normal. Calcificaciones en arterias coronarias. Linfonodos mediastínicos menores de 10 mm. Nódulo de 36 x 39 mm mediastínico derecho (previamente medía 24 mm), ubicado adyacente a la aorta ascendente y a la vena cava superior, de bordes bien definidos y densidad de líquido, sin alteraciones del tejido circundante. Dilatación esofágica con contenido líquido y gas, asociado a hernia hiatal por deslizamiento con fondo gástrico ascendido al tórax. Pequeña hernia diafragmática posterior izquierda con contenido adiposo.

Impresión:
Pequeños nódulos pulmonares derechos de naturaleza indeterminada, sin cambios. Imagen nodular quística mediastínica derecha, pudiera corresponder a quiste pericárdico. Hernia hiatal. Ateromatosis aortocoronaria.